Informe de TC de tórax
Hallazgos: Árbol traqueo-bronquial principal permeable. No se observan imágenes de condensación. Patrón de retículo subpleural bilateral asociado a escasa cantidad de bronquioloectasias por tracción predominantemente en las bases pulmonares y áreas de vidrio esmerilado de distribución peribroncovascular más prominentes en el lóbulo superior izquierdo y bases pulmonares. No se observan áreas de panal, focos de condensación ni nódulos. Leve patrón en mosaico, sin áreas de atrapamiento aéreo categóricas en adquisición espirativa. No se observa derrame pleural ni pericárdico. Corazón de tamaño normal. Grandes vasos mediastínicos de calibre y trayecto normales. Ateromatosis calcificada aortocoronaria y de vasos supraaórticos. Linfonodos mediastínicos aumentados de tamaño, el mayor en el grupo paratraqueal inferior derecho, mide 11 mm de eje menor. Esófago de grosor y calibre conservado. Cambios degenerativos de la columna dorsal. No se identifican lesiones traumáticas ni infiltrativas en el esqueleto torácico. Nódulo parcialmente calcificado en el lóbulo tiroideo izquierdo.
Impresión diagnóstica: Enfermedad pulmonar intersticial, con algunos elementos de fibrosis. Plantea el diagnóstico diferencial entre neumonía intersticial usual y no específica. Ateromatosis aortocoronaria y de vasos supraaórticos. Nódulo parcialmente calcificado tiroideo izquierdo